HALLAZGOS:
Vía aérea central permeable. Pulmones adecuadamente insuflados, sin imágenes de condensación. Las superficies de la pleura, y el pericardio no muestran alteraciones. El corazón y grandes vasos mediastino son de calibre y trayecto normal, calcificación ateromatosa de la aorta y las coronarias. No hay derrame pleural ni pericárdico. Pequeños linfonodos epipericárdicos derechos no confluentes. No se demostró lesión ósea destructiva, hay cambios degenerativos en columna dorsal y fracturas costales consolidadas a izquierda.

IMPRESIÓN:
Sin evidencia de diseminación torácica. Ateromatosis aortocoronaria.